INFORME DE TC DE TÓRAX
DESCRIPCIÓN DE HALLAZGOS: Árbol tráqueo-bronquial principal permeable. Campos pulmonares sin imágenes de condensación. Persisten pequeños nódulos paracisurales y de base pleural con aspecto de linfonodos intrapulmonares de hasta 3 mm en LSD y lóbulo medio. Nódulo pulmonar de 2 mm en segmento basal lateral del LID , sin cambios. Enfisema paraseptal leve en LSD. Grandes vasos mediastínicos de trayecto y calibre normal. Superficies pleural y pericardio sin alteraciones. No se observa derrame pleural. No se observan linfonodos mediastínicos aumentados de tamaño. Corazón de tamaño normal. Esqueleto torácico sin evidencias de lesiones traumáticas ni infiltrativas.
IMPRESIÓN: Pequeños nódulos pulmonares, estables en relación a estudio previo. Enfisema pulmonar leve.